Hallazgos:
Árbol traqueobronquial principal permeable. Ascenso de la cúpula frénica derecha. Atelectasias segmentarias basales en lóbulos inferiores y subsegmentarias en lóbulo medio, língula y lóbulo superior derecho. No se identifica nódulos sospechosos. Leve derrame pleural izquierdo. Corazón de tamaño normal. No se observa derrame pericárdico. Calcificaciones coronarias. Aumento de atenuación del tejido adiposo epipericárdico izquierdo, en un área de aproximadamente 39 x 22 mm, no se observa colecciones líquidas. Grandes vasos mediastínicos de calibre normal. El tronco de la arteria pulmonar mide 26 mm. Ateromatosis cálcica del arco aórtico, vasos supraaórticos y aorta descendente. No se observan adenopatías mediastínicas. Pequeño foco de enostosis en el tercer arco costal derecho. No se observan lesiones óseas de aspecto agresivo. Lesión con densidad tejido adiposo ovalada bajo el plano muscular profundo de la pared torácica anterolateral superior derecha, posiblemente lipoma. Lesiones focales hepáticas hipodensas derechas, posiblemente quistes. Nódulo suprarrenal izquierdo, con densidad de 2 UH, compatible con adenoma. Riñón izquierdo no visualizado.

Impresión diagnóstica:
Signos de infarto del tejido adiposo epipericárdico izquierdo. Atelectasias bilaterales. Leve derrame pleural izquierdo. Ateromatosis aortocoronaria.